TOMOGRAFÍA COMPUTADA DE TÓRAX

DESCRIPCIÓN DE HALLAZGOS:
Árbol traqueobronquial principal permeable. Pequeños focos de condensación y de relleno alveolar, asociado a numerosas opacidades centrolobulillares en vidrio esmerilado de distribución predominante peribronquial, que comprometen prácticamente todos los lóbulos del pulmón derecho y el lóbulo inferior izquierdo. Existen además escasos nódulos centrolobulillares en el lóbulo superior izquierdo. Pequeño granuloma calcificado en lóbulo medio de 4 mm, benigno. Superficie pleural y pericardio sin alteraciones. Corazón de tamaño normal. Calcificaciones en vasos coronarios, en DA y coronaria derecha. Grandes vasos mediastínicos de trayecto y calibre conservado. Como variante anatómica la carótida común izquierda nace del tronco arterioso braquiocefálico. No se observan adenopatías mediastínicas. Esqueleto torácico sin lesiones de aspecto infiltrativo ni destructivo evidentes.

IMPRESIÓN:
Focos de condensación y nódulos centrolobulillares multifocales, con mayor compromiso del campo pulmonar derecho, de probable origen infeccioso inflamatorio. Se sugiere control. Ateromatosis de vasos coronarios.